INFORME DE TC DE TÓRAX
HALLAZGOS: Árbol tráqueo-bronquial principal permeable. Grandes vasos mediastínicos de trayecto y calibre normal. Calcificaciones aórticas parietales. Pulmones bien insuflados. Nódulos subpleurales de 3 y 5 mm en segmentos lateral del LM y posterior del LII. Bandas atelectásicas bibasales. Opacidades basales posteriores de aspecto hipoventilatorio. No se observa derrame pleural. Múltiples adenopatías mediastínicas, las mayor de 15 y 17 mm de diámetro menor en ubicación paratraqueal inferior derecha y subcarinal. Corazón de tamaño normal. Nódulo tiroideo de 4 mm en lóbulo izquierdo. Cambios degenerativos en columna dorsal.
IMPRESIÓN: Adenopatías mediastínicas. Nódulos pulmonares indeterminados. Nódulo tiroideo